Informe de TC de tórax

Hallazgos:
Traquea y bronquios principales permeables. Pulmón derecho de menor volumen. Tenues opacidades micronodulares centrolobulillares mal definidas bilaterales de predominio en lóbulos superiores, posiblemente en relación con hábito tabáquico. Algunas áreas de enfisema paraseptal en ápices pulmonares. En el lóbulo superior derecho se identifica múltiples nódulos calcificados, asociados a atelectasia subsegmentarias y bandas parenquimatosas densas, de aspecto cicatricial. Atelectasia parcial de lóbulos inferiores, con algunas bronquiolectasias en su espesor. Corazón de tamaño normal. Pericardio sin alteraciones. Grandes vasos mediastínicos de calibre normal, permeables. El tronco de la arteria pulmonar mide 28 mm. Placas de ateroma calcificadas en aorta torácica, ramas supraaórticas y arterias coronarias. Linfonodo calcificado paratraqueal inferior derecho de 12 mm. Resto de linfonodos mediastínicos de tamaño conservado. No se identifican lesiones óseas destructivas. Fracturas costales bilaterales antiguas. Nódulos tiroideos hipodensos, de hasta 9 mm a izquierda.

Impresión:
Opacidades pulmonares y nódulos calcificados en el lóbulo superior derecho, de aspecto cicatricial. Leve enfisema pulmonar. Atelectasia parcial de lóbulos inferiores. Ateroesclerosis aortocoronaria y de troncos supraaórticos. Nódulos tiroideos.